Informe de TC de tórax

Antecedentes:
No mencionados en orden médica. Se cuenta con tomografía de ayer para comparar.

Descripción de hallazgos:
Vía aérea principal permeable. Tubo endotraqueal a 20 mm de la carina. Persisten las extensas condensaciones de ambos lóbulos inferiores así como los otros pequeños focos de condensación en el segmento anterior del lóbulo superior derecho. El control actual existe mejor insuflación del segmento anterior del lóbulo inferior derecho. Mínimo derrame pleural bilateral. Corazón sin cambios. Pericardio fino, sin derrame. Grandes vasos mediastínicos de trayecto y calibre normal. Catéteres venosos subclavio derecho y yugular izquierdo, sin cambios. Se ha instalado una vía venosa yugular derecha con extremo distal en vena cava superior. No se observan linfonodos mediastínicos mayores de 10 mm. Numerosas lesiones osteolíticas sin cambios Sonda enteral cursando por esófago, con extremo distal infradiafragmático.

Impresión:
Neumonía multifocal con extensas condensaciones en ambos lóbulos inferiores y en lóbulo superior derecho, que no han varíado significativamente.